Tomografía computada de tórax
Hallazgos: Tráquea de morfología y tamaño normal. Leve engrosamiento y dilatación bronquial en las regiones centrales de ambos pulmones, con aspecto de cambios inflamatorios. Adyacente a la cisura menor se visualiza un nódulo de 3 mm y adyacente a la cisura mayor derecha un pequeño nódulo de 2 mm. Nódulo de 2 mm en el segmento anterior del lóbulo inferior derecho. No se observan focos de condensación. No se observa enfisema. Banda lineal de aspecto residual en el lóbulo inferior izquierdo y en el lóbulo medio. Grandes vasos de configuración y calibre conservado. Ateromatosis aórtica. Corazón de tamaño normal. No se observa linfonodos hiliares o mediastínicos aumentados de tamaño. Glándula tiroides aumentada de tamaño, especialmente en el lóbulo izquierdo, extendiéndose hacia la región superior del tórax.
Impresión: Leve dilatación y cambios inflamatorios bronquiales bilaterales. Pequeños nódulos pulmonares derechos de naturaleza indeterminada Ateromatosis aórtica. Bocio.